Informe de TC de tórax
Hallazgos: Vía aérea central permeable. Pulmones bien insuflados, sin imágenes de consolidación ni nódulos mayores de 4 mm. No observo signos de enfermedad pulmonar intersticial. Corazón y estructuras vasculares mediastínicas de calibre y trayecto normal, escasas calcificaciones en arterias coronarias. No hay derrame pleural o pericárdico. Imágenes de abdomen superior muestran múltiples lesiones hipodensas hepáticas sugerentes de quistes.
Impresión: Ateromatosis coronaria.